INFORME DE TC DE TÓRAX
HALLAZGOS: Vía aérea principal permeable. Focos de condensación periféricos en segmentos basales de los lóbulos inferiores asociados a retículo periférico y escasas bronquielectasias por tracción. Otro pequeño foco de vidrio esmerilado periférico en língula. Nódulo sólido con patrón de calcificación benigno de 5 mm en segmento posterior del lóbulo superior derecho (imagen 133). Otro nódulo de morfología poligonal adyacente a cisura derecha con aspecto de linfonodo. No se identifica derrame pleural ni neumotórax. Corazón de tamaño normal, sin derrame pericárdico. Calcificaciones en arterias coronarias. Grandes vasos mediastínicos de trayecto y calibre normales. Ateromatosis calcificada de la aorta y vasos supraaórticos. Linfonodos calcificados paratraqueales inferiores derechos. No se identifica adenopatías mediastínicas. No se identifica lesiones óseas de aspecto agresivo en esqueleto torácico.
IMPRESIÓN DIAGNÓSTICA: Focos de condensación y vidrio esmerilado bilaterales, de aspecto inflamatorio - infeccioso. Dada su distribución y contexto epidemiológico, se sugiere descartar infección por Covid 19. Ateromatosis aórtica y coronaria.